Antecedentes clínicos: CA de páncreas en tratamiento. Se cuenta con exámenes previos para comparar.
Hallazgos: Tráquea y bronquios permeables. Pequeñas imágenes nodulares pulmonares menores de 4 mm, sin cambios en los controles. No han aparecido focos de condensación u otros nódulos. Superficies pleurales normales, sin derrame. Grandes vasos del mediastino y corazón sin cambios. No se observan linfonodos hiliares o mediastínicos aumentados de tamaño. No se observan adenopatías cervicales y supraclaviculares. Estructura ósea sin lesiones.
Impresión diagnóstica: Examen sin cambios al comparar con estudios anteriores. Pequeños nódulos estables.